TC DE TÓRAX
HALLAZGOS: Examen limitado por hipoinsuflación y abundantes artefactos de movimiento respiratorio. En estas condiciones, el árbol traqueo-bronquial principal impresiona permeable, con algunas secreciones. Leve engrosamiento de las paredes bronquiales en forma difusa. Derrame pleural bilateral de leve cuantía, mayor a derecha. Condensaciones y atelectasias de los segmentos basales laterales y posteriores de ambos lóbulos inferiores. Imágenes de relleno alveolar asociadas a vidrio esmerilado parcheadas, con algunas imágenes nodulares centrolobulillares pequeñas con morfología de árbol en brote, distribuidas principalmente en los segmentos superiores y basales posteriores y mediales de ambos lóbulos inferiores, con algunas otras en el segmento lateral del lóbulo medial. Quiste pulmonar en el segmento lingular lateral izquierdo de 13 mm. No se observan nódulos pulmonares mayores de 3 mm. Corazón de aumentado de tamaño. No se observa derrame pericárdico. Grandes vasos mediastínicos de trayecto normal. Dilatación de la raíz aortica de hasta 35 mm. Ateromatosis calcificada de la aorta torácica y sus ramas coronarias y supraaortica. No se observan linfonodos mediastínicos aumentados de tamaño. Placa pleural calcificada supradiafragmática izquierda Esqueleto torácico sin lesiones óseas destructivas. Cambios degenerativos multisegmentarios de la columna dorsal.
IMPRESIÓN: Focos de relleno alveolar en ambos lóbulos inferiores de aspecto inespecífico, que pudieran corresponder a causa inflamatoria/infecciosa. Condensaciones - atelectasias en ambos lóbulos inferiores. Correlacionar con antecedentes clínicos. Derrame pleural bilateral de leve cuantía. Cardiomegalia y dilatación de la raíz aortica. Ateromatosis calcificada aortocoronaria. Placa pleural calcificada, posiblemente secundaria a exposición a asbestos.